Tomografía computada de tórax
Descripción de hallazgos: Se logra adecuada opacificación de la arteria pulmonar, la que es de calibre normal a nivel de su tronco principal. Defectos de llene endoluminales compatible con trombos a nivel de la rama para los segmentos basal, medial y posterior derechos, asociado a dilatación de estas ramas. Vasos mediastínicos principales de configuración habitual. Placas ateromatosas calcificadas en arco aortico. Algunos linfonodos mediastínicos no mayores de 10 mm. Arbol traqueobronquial principal permeable, con tenue engrosamiento peribroncovascular central. No se observan focos de condensación pulmonar ni nódulos. No hay evidencias de neumotórax ni derrame pleural. Corazón de tamaño normal. No hay signos de derrame pericárdico. La relación del tamaño entre ventrículo ventrículo derecho y ventrículo izquierdo menor a 1.
Impresión diagnóstica: Tromboembolismo pulmonar para las ramas de los segmentos basal, medial y posterior derechos.